TC de tórax
Hallazgos: Examen limitado por hipoinsuflación pulmonar y artefacto de movimiento. Tráquea y vía aérea principal permeable. Pulmones hipoinsuflados, sin imágenes evidentes de focos de condensación. Opacidad en vidrio esmerilado difusa bilateral en el contexto de hipoventilación. No se identifica derrame pleural ni neumotórax. Opacidades lineales basales posteriores bilaterales de aspecto atelectásico. Grandes vasos mediastínicos de aspecto tomográfico conservado. No se identifican linfonodos aumentados de tamaño mediastínicos. Corazón de tamaño normal, con leve derrame pericárdico. Aorta torácica de configuración habitual.
Impresión: Bandas atelectásicas bibasales. Examen sin evidencias de neumonía.